HALLAZGOS:
Vía aérea principal permeable. No se observa imágenes de condensación. Enfisema paraseptal y centro lobulillar de predominio en lóbulos superiores. Escasas densidades reticulares en la periferia de ambos campos pulmonares, de predominio basal asociado a algunos bronquiolectasias por tracción en los lóbulos inferiores. densidades en vidrio esmerilado y pequeñas formaciones quísticas. No se observa panalización. Grandes vasos mediastínicos de trayecto conservado. Arteria pulmonar de calibre normal. Fracturas por aplastamiento de cuerpos vertebrales dorsales. Calcificaciones en arterias coronarias. Quiste renal izquierdo de 10 mm. Nefrolitiasis bilateral no obstructiva, con cálculos de 2 y 4 mm.

IMPRESIÓN:
Sin evidencias macroscópicas de diseminación intratorácica de su enfermedad de base. Enfisema pulmonar. Las densidades perifericas asociadas a pequeños quistes pueden corresponder a areas de neumonia descamativa si existe antecedente de tabaquismo. Ateromatosis cálcica aórtica y de arterias coronorias. Nefrolitiasis bilateral no obstructiva. Pequeño quiste renal izquierdo. Fracturas por aplastamiento de cuerpos vertebrales dorsales.